HALLAZGOS: Árbol tráqueo-bronquial principal permeable. Grandes vasos mediastínicos de trayecto y calibre normal. Ateromatosis de aorta descendente. No se observan imágenes de condensación ni nódulos. Opacidades basales posteriores de aspecto hipoventilatorio. No se observa derrame pleural. No se observa linfonodos mediastínicos aumentados de tamaño. Corazón de tamaño normal.
IMPRESIÓN DIAGNÓSTICA: Ateromatosis aortica